Tomografía computada de tórax

Descripción de hallazgos:
Vía aérea central permeable. Pulmones escasamente insuflado, presentando atelectasia pasiva en los segmentos basales de ambos lóbulos inferiores mayor izquierda, gruesa calcificación contactando plano pleural en el lóbulo inferior derecho, de aspecto residual. Pequeñas y escasas opacidades peribronquiales en el lóbulo superior derecho, consistente con bronquiolitis. No existe derrame pleural. Imagen de adherencia pleural en el seno costofrénico izquierdo asociado a proliferación de la grasa extrapleural sin evidenciar colecciones. Calcificaciones ganglionares en hilio pulmonar derecho. Moderada calcificación de arterias coronarias. Dilatación del tronco pulmonar hasta 36 mm.

Impresión:
Examen sin evidencia de colecciones torácicas así como tampoco derrame pleural. Atelectasias bibasales. Signos de enfermedad granulomatosa antigua, en lóbulo inferior derecho y ganglios regionales calcificados. Signos de hipertensión pulmonar.